Tomografía computada de tórax

Descripción de hallazgos:
Arbol traqueobronquial principal permeable. Grandes vasos mediastínicos de calibre y trayecto normal. Pulmones adecuadamente insuflados, sin imágenes de condensación. Algunos signos de fibrosis en los segmentos inferiores y basales posteriores caracterizados por patrón reticular intralobulillar y bronquioloectasias por tracción de predominio izquierdo. No se observa panalización. Múltiples adenopatías supraclaviculares, cervicales bajas y axilares, la mayor de ellas de 3 cm a nivel axilar derecho. Adenopatía en ventana aortopulmonar de 1,6 cm. No se observa derrame pleural ni neumotórax. Corazón de tamaño normal. Mínimo derrame pericárdico.

Impresión:
Múltiples adenopatías supraclaviculares, axilares, cervicales bajas y en ventana aortopulmonar sugerentes de síndrome linfoproliferativo. Enfermedad pulmonar intersticial difusa con algunos signos de fibrosis, con patrón no UIP. Nódulo pulmonar calcificado en el segmento ápico-posterior de lóbulo superior izquierdo, de características benignas.